Tomografía computada de tórax
Hallazgos: Árbol tráqueo-bronquial principal permeable. Estabilidad en el número y tamaño de los pequeños nódulos sólidos bilaterales, en número mayor a 10, de distribución aleatoria, el mayor en el lóbulo medio paracisural de 6 mm. No se observan imágenes de condensación. Tenues opacidades reticulares subpleurales en el segmento superior del lóbulo inferior derecho, de similar extensión que en el estudio previo. Superficies pleurales y pericardio sin alteraciones. No se observa derrame pleural. Corazón de tamaño normal. Dilatación del tronco de la arteria pulmonar, mide 32 mm. El resto de los grandes vasos mediastínicos presentan calibre normal. No se observa linfonodos mediastínicos aumentados de tamaño. Esqueleto torácico sin lesiones de carácter agresivo. Cambios degenerativos de la columna dorsal. Fractura antigua del arco posterior de octava y novena costillas derechas.
Impresión: Nódulos pulmonares bilaterales, sin cambios. Dilatación del tronco de la arteria pulmonar. Mínimo compromiso intersticial del lóbulo inferior derecho, estable.